TC de tórax

Hallazgos:
Examen técnicamente adecuado, con buena opacificación de la arteria pulmonar y sus ramas. Defectos de llene central en el árbol arterial pulmonar compatibles con trombos, que comprometen el segmento distal de la rama principal derecha, con extensión hacia la rama interlobar y ramas segmentarias del lóbulo inferior derecho. También se observa compromiso del segmento posterior del lóbulo superior derecho, asociado a imagen de condensación pulmonar de morfología cuneiforme y de base pleural, con escaso realce heterogéneo. Se observan otros defectos de llene en los segmentos basales anteromedial y lateral del lóbulo inferior izquierdo. Tronco de la arteria pulmonar de 29 mm de diámetro, sin cambios. Cámaras cardiacas de tamaño conservado, con relación VD/VI < 1. Calcificaciones en vasos coronarios. Restantes grandes vasos mediastínicos de calibre conservado. Placas ateromatosas calcificadas en aorta. Reservorio de quimioterapia en región pectoral derecha, con extremo distal del catéter en vena cava superior. No se observa derrame pleural ni pericárdico. No se identifican linfonodos mediastínicos aumentados de tamaño. Árbol traqueo-bronquial principal permeable. Secreciones traqueales y en bronquio fuente izquierdo escasas. Imágenes de atenuación en vidrio esmerilado bilateral de predominio posterior, que pudiera ser por fenómenos de hipoventilación o residuales. Bandas atelectásicas bibasales, mayores a derecha. Persiste escaso retículo bibasal. No se identifica panalización ni bronquiectasias. Esqueleto torácico sin lesiones infiltrativas evidentes.

Impresión diagnóstica:
Tromboembolismo pulmonar bilateral de rama principal derecha y segmentario bilateral de aspecto reciente, con foco de condensación sugerente de infarto pulmonar. No asocia signos de sobrecarga ventricular derecha. Escasas opacidades reticulares bibasales posiblemente residuales de su compromiso intersticial previo. Ateromatosis aortocoronaria.